Tomografía computada de tórax

Descripción de hallazgos:
Arbol tráqueo bronquial principal permeable. No se observan imágenes de condensación. Nódulos pulmonares sólidos bilaterales, los mayores de 4 mm. ubicado en el segmento apical del lóbulo superior derecho y en el segmento posterior del lóbulo inferior derecho. No se observa derrame pleural ni neumotórax. La aorta ascendente mide 45 mm. y el tronco de la arteria pulmonar 38 mm. No se observan linfonodos mediastínicos aumentados de tamaño. Esófago con contenido líquido en su interior, con ascenso del fondo gástrico a nivel intratorácico, compatible con una hernia hiatal. Pequeña calcificación del segmento posterior del lóbulo tiroídeo izquierdo, de aspecto inespecífico.

Impresión:
Nódulos pulmonares de aspecto indeterminado. Dilatación de la aorta ascendente y del tronco de la arteria pulmonar. Hernia hiatal por deslizamiento.